Informe de TC de tórax
Antecedentes clínicos: Control de nódulos pulmonares. Se compara con tomografía de febrero de 2018.
Hallazgos: Tráquea y bronquios permeables. Opacidades pleuroparenquimatosas apicales sin cambios. Nódulo pulmonar periférico de 6 mm en el lóbulo superior derecho (imagen 109) sin cambios al comparar con estudio previo. El nódulo pulmonar inferior izquierdo de 6 mm, también sin variaciones (imagen 207). No han aparecido otros nódulos. No se observan focos de condensación o derrame pleural. Grandes vasos y corazón sin cambios. No se observan adenopatías hiliares o mediastínicas. Estructura ósea sin lesiones destructivas o infiltrativas.
Impresión: Nódulos pulmonares sin cambios al comparar con estudio previo.